INFORME DE TC DE TÓRAX
HALLAZGOS: Tráquea permeable. Imagen nodular endobronquial de 16 mm, en el segmento proximal del bronquio para el lóbulo superior derecho, la cual determinada una condensación-atelectasia parcial de dicho lóbulo, con presencia de tapones mucosos en los bronquios segmentarios. Adyacente a este foco de condensación, en el mismo lóbulo, se observan algunas imágenes en árbol en brote. No se observan nódulos pulmonares mayores a 4 mm. Superficies pleurales y pericardio sin alteraciones. Corazón de tamaño normal. Grandes vasos mediastínicos de trayecto y calibre normales. Adenopatía paratraqueal baja derecha y subcarinales de hasta 14 mm. Esqueleto torácico sin lesiones traumáticas ni infiltrativas evidentes.
IMPRESIÓN: Imagen nodular endoluminal en el bronquio para el lóbulo superior derecho, determinando condensación - atelectasia parcial de dicho lóbulo, con signos de bronquiolitis sobreagregada, probablemente infecciosa. Para la correcta caracterización de dicho nódulo se sugiere complementar con fibrobroncoscopia. Adenopatías mediastínicas.